Informe de TC de tórax

Descripción de hallazgos:
Árbol tráqueo-bronquial principal permeable. Atelectasia subsegmentaria lingular inferior, sin cambios. Tenues opacidades reticulares periféricas de predominio en zonas de declive que en las adquisiciones en prono remiten, lo que corresponde a zonas hipoventiladas. No se observa foco de condensación ni nódulos mayores a 4 mm. Superficies pleurales sin alteraciones. No se observa derrame pleural Corazón de tamaño normal. Persiste leve derrame pericárdico. Linfonodos cervicales inferiores, paracardíacos y paraesofágicos de tamaño normal y menores que en examen previo. No se observa linfonodos mediastínicos ni hiliares mayores de 10 mm. Persiste imagen nodular de bordes bien definidos en el mediastino anterior, de densidad líquida, que mide 18 x 17 x 32 mm en sus ejes principales,que contacta la superficie pericárdica, que no ha variado significativamente con respecto a exámenes previos. Esqueleto torácico sin lesiones traumáticas ni infiltrativas. Reservorio de quimioterapia en el tejido celular subcutáneo sobre el músculo pectoral mayor derecho con extremo distal de catéter insinuado en aurícula derecha. Hernia diafragmática posterior derecha con contenido adiposo sin cambios.

Impresión:
Lesión de aspecto quístico del mediastino anterior sin cambios, puede corresponder a quiste pericárdico. Leve derrame pericárdico.